TC de tórax

Descripción de hallazgos:
Examen técnicamente adecuado, buena opacificación del tronco arteria pulmonar y sus ramas. No se observan defectos de llene sugerentes de trombos. Corazón de tamaño normal, con relación VD/VI < 1. No se observa derrame pericárdico. Tronco de la arteria pulmonar de calibre normal, mide 20 mm. Restante grandes vasos mediastínicos de trayecto calibre normales. Ateromatosis aórtica y de troncos supraaórticos. Calcificaciones coronarias. Superficies pleurales sin alteraciones. Vía aérea central permeable. No se observan focos de condensación ni nódulos sospechosos. Trazas de enfisema centroacinar. No observo adenopatías mediastínicas, hiliares ni axilares. Sonda enteral avanzada estómago. Lesión focal hepática en segmento posterior del lóbulo derecho que mide 10 mm con contenido densidad grasa.

Impresión:
Examen negativo para tromboembolismo pulmonar. Ateromatosis aortocoronaria y de troncos supraaórticos. Mínimo enfisema pulmonar. Lesión focal hepática con contenido graso parcialmente caracterizable en este estudio.